Descripción de hallazgos: Árbol traqueo-bronquial principal permeable. Múltiples opacidades parchadas en ambos pulmones, de predominio en los lóbulos superiores, asociado extensas áreas con árbol en brote, sugerentes de diseminación endrobronquial. Superficies pleurales y pericardio sin alteraciones. Corazón de tamaño normal. Grandes vasos mediastínicos de trayecto y calibre normales. No se observan linfonodos mediastínicos aumentados de tamaño. Esqueleto torácico sin lesiones.
Impresión diagnóstica: Signos tomográficos de tuberculosis pulmonar difusa.